Informe de TC de tórax
Hallazgos: Examen técnicamente adecuado, con buena opacificación de la arteria pulmonar y sus ramas. No se observan defectos de llene en el árbol arterial pulmonar compatibles con trombos. Tronco de la arteria pulmonar de 30 mm de diámetro, de leve menor tamaño que en estudio previo. Cámaras cardiacas de tamaño conservado, con relación VD/VI menor a 1. Grandes vasos mediastínicos de calibre conservado. Pequeñas placas de ateroma calcificadas aórticas. Catéter venoso central izquierdo con extremo distal en vena innominada. Persisten las adenopatías subcarinales y subaórticas, de hasta 12 mm. No se observa derrame pleural derecho. Se ha hecho evidente derrame pleural laminar izquierdo. Árbol traqueo-bronquial principal permeable, con extremo distal del tubo de traqueostomía a 50 mm de la carina. En el presente control persisten las opacidades pulmonares bilaterales en vidrio esmerilado, de similar distribución y extensión, asociado a focos de condensación predominantemente en ambas bases, de menor extensión que en estudio previo. Sonda con extremo distal en cuerpo gástrico. Resto del estudio no ofrece nuevos hallazgos de relevancia que consignar.
Impresión diagnóstica: Examen sin evidencias de tromboembolismo pulmonar. Neumopatía multifocal, de similar distribución, con leve menor compromiso condensante en comparación a estudio previo. Dilatación del tronco de la arteria pulmonar. Derrame pleural laminar izquierdo. Resto sin cambios.